Antecedentes clínicos:
EPOC tabáquico. Enfermedad pulmonar difusa

Hallazgos:
Árbol traqueo-bronquial principal permeable. Pulmones adecuadamente insuflados sin imágenes de condensaciones. No se observan nódulos mayores de 4 mm. Superficies pleurales y pericardio sin alteraciones. Corazón de tamaño normal. Grandes vasos mediastínicos de calibre y trayecto normal. Ateromatosis calcificada aorto-coronaria. Linfonodos mediastínicos de tamaño normal. Espondilosis dorsal, no se observan lesiones óseas traumáticas ni destructivas. Quistes renales.

Impresión:
Examen sin hallazgos sugerentes de enfermedad pulmonar difusa Ateromatosis aorto-coronaria.